Informe de TC de tórax
Hallazgos: No se observa neumotórax. Enfisema paraseptal y centro lobulillar en ambos pulmones. Nódulo de 4 mm de diámetro en el segmento basal lateral del lóbulo inferior izquierdo de aspecto indeterminado. Nodulo adosado a la superficie pleural de 5 mm en el segmento basal lateral, de aspecto benigno. Pequeños nódulos centrolobulillares agrupados de aproximadamente 2 mm de diámetro en el segmento anterior del lóbulo superior derecho posiblemente por impactación mucosa de la vía aérea pequeña. Nódulo poligonal de 3 mm de diámetro en el lóbulo superior derecho., de aspecto benigno El árbol traqueo bronquial se observa permeable. Placas calcificadas en las paredes aórticas. Cámaras cardiacas de tamaño normal.
Impresión: Enfisema pulmonar. Pequeños nódulos pulmonares de naturaleza indeterminada y otros de aspecto benigno.